TC DE TÓRAX

HALLAZGOS:
Enfisema centrolobulillar y paraseptal. Se observa varias opacidades nodulares centrolobulillares mal definidas y algunas con configuración en árbol brote, compatible con cuadro infeccioso de la vía aérea pequeña. Las imágenes comprometen principalmente los lóbulos superiores y segmentos superiores de los lóbulos inferiores. No se observa focos de condensación. El árbol traqueo bronquial principal se observa permeable. Las estructuras vasculares mediastínicas no presentan alteraciones, salvo algunas placas calcificadas en las paredes aórticas. No se observa linfonodos mediastínicos aumentados de tamaño. Cámaras cardíacas de tamaño normal. No se observa derrame pleural.